TC de tórax

Descripción de hallazgos:
Árbol traqueo-bronquial principal permeable. Pulmones adecuadamente insuflados, sin imágenes de condensación. Nódulo de 4 mm en el segmento superior del LID, sin cambios. No han aparecido nuevos nódulos. Leve enfisema paraseptal apical bilateral. Bandas cicatriciales y dilatación bronquial focal en el LII. Superficies pleurales y pericardio sin alteraciones. Corazón de tamaño normal. Relación VD/VI < 1. Tronco de la arteria pulmonar de 29 mm de diámetro, sin cambios. No se visualizan los defectos de llene de la arteria pulmonar derecha previamente descritos. El resto de los grandes vasos mediastínicos de trayecto y calibre normales. Ateromatosis aortica. No se observan linfonodos mediastínicos aumentados de tamaño. Esqueleto torácico sin lesiones traumáticas ni infiltrativas evidentes.

Impresión diagnóstica:
Nódulo pulmonar derecho de naturaleza indeterminada. Escaso enfisema pulmonar. Bandas cicatriciales y dilatación bronquial focal en el LII. Ateromatosis aortica